Descripción de hallazgos: Vía aérea principal permeable. Persisten imágenes de condensación bilaterales, algunas de ellas ubicadas en los lóbulos superiores actualmente de menor densidad que en el examen previo. Áreas de opacidad en vidrio esmerilado parchadas bilaterales, asociadas a engrosamiento septal mayor a derecha, sin cambios significativos. Derrame pleural bilateral, mayor a derecha, de mayor cuantía que en examen previo, asociado a atelectasia pasiva de los lóbulos inferiores. No se observa neumotórax. Aorta de trayecto y calibre conservados, con placas de ateromas parietales calcificadas. Severa dilatación del tronco de la arteria pulmonar y de sus ramas principales y segmentarias, aunque de leve menor tamaño que en examen previo (actualmente el tronco mide 50 mm, previamente medía 59 mm). Corazón aumentado de tamaño. Leve derrame pericárdico. Linfonodos mediastínicos sin cambios. Catéter venoso yugular derecho, con extremo en tronco venoso braquiocefálico derecho. Sonda enteral con extremo infradiafragmático. Esternotomía con alambres de cerclaje continuos.
Impresión: Focos de condensación bilaterales y áreas parcheadas de vidrio esmerilado, asociado a engrosamiento septal, de leve menor magnitud que en examen previo. Derrame pleural bilateral, algo mayor a derecha y leve derrame pericárdico. Severa dilatación del tronco de la arteria pulmonar y ramas principales, compatibles con hipertensión pulmonar, de leve menor tamaño que en examen previo. Cardiomegalia.